Hallazgos:
Árbol traqueobronquial permeable. Bronquiectasias en segmento anterior del lóbulo superior derecho. No se observan imágenes de condensación ni nódulos (nódulo 2mm imagen 227 ) Retículo intralobulillar bilateral, subpleural y peribroncovascular, difuso de predominio posterior y basal, sin panal. Enfisema centrolobulillar y paraseptal de mayor predominio en pulmón derecho, difuso, con formación de bulas subpleurales, siendo la mayor de 35 mm a nivel de segmento anterior del LID. Tenues opacidades centrolobulillares de predominio en lóbulos superiores compatibles con bronquiolitis respiratoria. Grandes vasos mediastínicos de trayecto y calibre normales. Placas de ateroma calcificadas en vasos supraaórticos y aorta descendente. Superficies pleurales y pericardio sin alteraciones. Corazón de tamaño normal. Marcapaso bicameral con extremos distales en Aurícula y ventrículo derecho. No se observan linfonodos mediastínicos aumentados de tamaño. Espondilosis de columna dorsal. Esqueleto torácico sin lesiones traumáticas ni infiltrativas evidentes.

Impresión:
Enfisema pulmonar moderado, bronquiolitis respiratoria con fibrosis, entidades vinculada al hábito tabáquico. Ateromatosis cálcica en vasos supraaórticos y aorta descendente.